TC de tórax
Hallazgos: Aorta y árbol traqueo bronquial principal permeable. Extenso derrame pleural a derecha, con atelectasia pasiva del lóbulo inferior y medio. No se observan signos de loculación. No se observan nódulos pulmonares sospechosos en el pulmón izquierdo ni en el lóbulo superior derecho. Corazón de tamaño normal. Superficies pericárdicas sin alteraciones. Grandes vasos mediastínicos de calibre y trayecto conservados. No se observan linfonodos mediastínicos mayores de 10 mm de diámetro menor. Esqueleto torácico sin lesiones traumáticas destructivas evidentes. Nódulos tiroideos izquierdos de hasta 11 mm
Impresión: Moderado derrame pleural derecha con atelectasia pasiva del lóbulo inferior derecho y medio. Nódulos tiroideos. Se sugiere caracterizar con ultrasonido.